TOMOGRAFÍA COMPUTADA DE TÓRAX

DESCRIPCIÓN DE HALLAZGOS:
Árbol traqueobronquial principal permeable. Bronquiectasias cilíndricas en las regiones basales y mediales de ambos lóbulos inferiores, segmento anterior de ambos lóbulos superiores y língula, asociado a moderado engrosamiento bronquial, tapones mucosos y atelectasia en el segmento basal posterior derecho. Pequeño foco de relleno alveolar en el segmento basal medial derecho asociado a pequeños nódulos centrolobulillares y leve aumento de atenuación en vidrio esmerilado. También se observan bandas atelectásicas subsegmentarias en la base izquierda en relación a bronquiectasias descritas- No se observa nódulos sospechosos. Superficies pleurales y pericardio sin alteraciones. Corazón de tamaño normal. No se observa derrame pericárdico. Grandes vasos mediastínicos de trayecto y calibre normales. No se observa linfonodos mediastínicos aumentados de tamaño. No se aprecia lesiones óseas traumáticas ni destructivas. Catéter subclavio derecho con reservorio. Presenta su extremo distal en vena cava superior. Resto sin cambios.

IMPRESIÓN DIAGNÓSTICA:
Bronquiectasias bilaterales de predominio basal, principalmente en los lóbulos inferiores. Pequeño foco de condensación basal medial derecho y signos inflamatorios de la vía aérea.